TC DE TÓRAX
DESCRIPCIÓN DE HALLAZGOS: Árbol tráqueo bronquial principal permeable. No se observan imágenes de condensación ni nódulos mayores a 4 mm. Derrame pleural bilateral moderado mayor a izquierda asociado a atelectasias pasivas bilaterales. No se observa derrame pericárdico. Corazón de tamaño levemente aumentado principalmente a nivel de aurícula izquierda. Grandes vasos mediastínicos de trayecto y calibre conservado. Placas ateromatosas calcificadas de pared aórtica y vasos supra aórticos. Linfonodos de 10 mm del espacio pre vascular de aspecto reactivo. No se observan colecciones en el mediastino. Esofagostomía cervical baja permeable, con paredes esofágicas levemente engrosadas y canulada por una sonda enteral cuyo extremo distal se encuentra avanzada al abdomen. Leve cantidad de líquido peri esofágico, en ubicación retro crural con dos tubos de drenaje uno de ellos avanzado al mediastino, improntando parcialmente al lóbulo inferior del pulmón ipsi lateral. No se observan colecciones definidas. No hay evidencias de captación de contraste. No se observa lesiones óseas destructivas en el esqueleto torácico. Escasa cantidad de burbujas aéreas peri esófago estomago.
IMPRESIÓN DIAGNÓSTICA: Escasa cantidad de líquido mediastínico retrocrural con tubos de drenaje adyacente. Moderada cantidad de derrame pleural bilateral, mayor a izquierda, con atelectasias bilaterales. Ateromatosis aórtica.